TC de tórax
Descripción de hallazgos: Examen técnicamente adecuado, con buena opacificación de la arteria pulmonar y sus ramas. No se observan defectos de llene en el árbol arterial pulmonar compatibles con trombos. Tronco de la arteria pulmonar de 20 mm de diámetro. Cámaras cardiacas de tamaño conservado, con relación VD/VI < 1. Grandes vasos mediastínicos sin alteraciones. Leve ateromatosis cálcica en el cayado de la aorta. No se observan linfonodos mediastínicos aumentados de tamaño. Superficies pleurales y pericardio sin alteraciones. Árbol traqueo-bronquial principal permeable. Foco de relleno alveolar basal derecho asociado a atelectasias subsegmentarias. Moderado-severo enfisema centrolobulillar, de predominio hacia los ápices. No se observa nódulos sospechosos. Esqueleto torácico sin lesiones traumáticas ni infiltrativas evidentes.
Impresión diagnóstica: Examen sin evidencias de tromboembolismo pulmonar. Foco de relleno alveolar basal posterior derecho de probable origen inflamatorio-infeccioso. Moderado-severo enfisema. Leve ateromatosis cálcica de la aorta torácica.